DESCRIPCIÓN DE HALLAZGOS: Árbol tráqueo bronquial principal permeable. Signos de lobectomía superior izquierda. En el segmento posterior del lóbulo superior derecho se han hecho menos evidentes las opacidades focales descritas en el estudio previo, actualmente conforman tenues opacidades centro lobulillares algo confluentes que impresionan corresponder a signos de impactación mucosa. Nódulo pulmonar sólido poligonal adosado a la cisura menor sin cambios, actualmente mide 4 mm (Imagen 76). Se identifica un segundo nódulo subpleural en el segmento antero medial del lóbulo inferior izquierdo de 5 mm, sin cambios (Imagen 84). No se identifican otros nódulos mayores de 5 mm. No se observa derrame pleural. Pericardio sin alteraciones. Corazón de tamaño normal. Ateromatosis cálcica de arterias coronarias. Grandes vasos mediastínicos de calibre y trayecto normales. Calcificaciones parietales aórticas y de tronco supra aórticos. Persisten adenopatías mediastínicas paratraqueal inferior derecha y subaórtica de hasta 16 mm, sin cambios significativos. Adenopatía hiliar derecha de 15 mm, sin cambios. No se identifica la aparición de nuevas adenopatías. Bocio multinodular intra torácico, sin cambios. Esqueleto óseo torácico, sin lesiones traumáticas ni infiltrativas evidentes. Resto sin variaciones significativas.
IMPRESIÓN: Las opacidades focales descritas en el segmento posterior del lóbulo superior derecho, descritas impresionan en la actualidad corresponder a lesiones residuales y de impactación mucosa. Nódulos pulmonares bilaterales, de naturaleza indeterminada, estables en tamaño. Adenopatías hiliares y mediastínicas sin cambios. Resto sin variaciones significativas.